Hallazgos:
Se logra adecuado contraste a nivel de arteria pulmonar y ramas segmentarias. No se observan defectos de llene sugerentes de trombos. Arteria pulmonar a nivel de la bifurcación aumentada de calibre, mide 30 mm. Corazón aumentado de tamaño, con relación VD/VI mayor a 1. Grandes vasos mediastínicos de trayecto y calibre normal. Árbol tráqueo-bronquial principal permeable. Se aprecia enfermedad pulmonar difusa, caracterizada por patrón reticular asociado a bronquiectasias por tracción y panalización,. En el eje cráneo caudal se aprecia discreto predominio basal y en el plano axial la distribución es central y periférica. No se observa derrame pleural. Se observan numerosos linfonodos mediastínicos e hiliares, los mayores de hasta 17 mm en el eje menor.

Impresión diagnóstica:
Fibrosis pulmonar con patrón de posible UIP.